TC DE TÓRAX
HALLAZGOS: Vía aérea principal permeable. No se observan nódulos pulmonares de aspecto sospechoso. Persiste el patrón intersticial difuso descrito en examen reciente. Comparativamente en este control han aparecido nuevos pequeños focos de condensación y vidrio esmerilado que comprometen la língula. Las restantes áreas de vidrio esmerilado, relleno alveolar y focos de condensación, persisten sin cambios significativos. No se han agregado derrame pleural ni pericárdico. Extensas ateromatosis mixta aórtica y calcificaciones en vasos coronarios. Cambios postquirúrgicos de revascularización miocárdica. Corazón de tamaño normal. Múltiples adenopatías mediastínicas, sin variación. Resto del estudio sin nuevos hallazgos.
IMPRESIÓN DIAGNÓSTICA: Enfermedad pulmonar intersticial difusa, con mínima fibrosis, con patrón no UIP. En control actual se han agregado focos de condensación y en vidrio esmerilado en la língula. Considerar compromiso infeccioso sobreagregado.